Tomografía computada de tórax
Descripción de hallazgos: Árbol traqueo-bronquial de pared engrosada, permeable. En el tercio superior de la tráquea se identifica pequeño traqueocele de 7 mm. leve enfisema pulmonar. Bronquiectasias y bronquielectasias por tracción en ambos lóbulos superiores asociados a cambios fibrosos pleuroparenquimatosos de origen secuelar mayor a izquierda y en el lóbulo inferior izquierdo, con disminución de volumen pulmonar izquierdo. Se identifican algunas imágenes nodulares sólidas, las de mayor tamaño en lóbulo medio de 5 mm (imagen 155) y segmento lateral del lóbulo inferior de hasta 6 mm (Imágenes 200 y 203) y una en vidrio esmerilado lingular de hasta 8 mm (imagen 140). También se identifica un grupo de micronódulos en la língula, la mayor de ellos calcificados. Pequeño quiste pulmonar aislado de 9 mm en el segmento basal posterior derecho. No se identifican imágenes de condensación, derrame pleural ni neumotórax. Corazón de tamaño normal. No se identifica derrame pericárdico. Ateromatosis de arterias coronarias. Grandes vasos mediastínicos de trayecto y calibre normales. Ateromatosis aórtica. No se observan linfonodos mediastínicos aumentados de tamaño. Esqueleto torácico sin lesiones ósea traumáticas ni destructivas.
Impresión: Nódulos pulmonares sólidos y en vidrio esmerilado, de carácter indeterminado, se sugiere controlar. Cambios cicatriciales de predominio superior bilateral. Ateromatosis aórtica y de arterias coronarias.